Tomografía computada de tórax

Hallazgos:
Los pequeños nódulos pulmonares visualizados en parénquima pulmonar no presentan variaciones de morfología ni tamaño. No se observa aparición de otros nódulos. No se observan focos de condensación ni signos de enfermedad intersticial. Imagen pleural quística subpleural izquierda sin cambios. Grandes vasos de configuración y calibre conservado. No se observa linfonodos hiliares o mediastínicos aumentados de tamaño. Ateromatosis aórtica. Corazón de tamaño normal.

Impresión:
Control Ca de recto. Pequeños nódulos pulmonares sin variaciones al comparar con estudio previo.